TOMOGRAFÍA COMPUTADA DE TÓRAX

DESCRIPCIÓN DE HALLAZGOS:
Tráquea y bronquios principales permeables. En el parénquima pulmonar persisten escasos micronódulos en ambos campos pulmonares sin variación y nódulo de mayor tamaño de aproximadamente 6 mm en el segmento lingular inferior, el cual no ha variado significativamente. No se han agregado nuevas imágenes nodulares sospechosas. La opacidad del parénquima pulmonar es tenuemente inhomogénea con áreas de atrapamiento aéreo basales. Nódulo subpleural de 5 mm basal posterior en lóbulo inferior izquierdo, sin variación. En el mediastino se ven adenopatías paratraqueales inferiores, ya presentes en estudio previo, sin variación. También adenopatías en los hilios pulmonares y en la región subcarinal, que han permanecido estables. El corazón es de tamaño normal. No hay derrame pleural ni derrame pericárdico. En el aspecto anterior del hombro derecho, adyacente al plano del músculo subescapular se ve una colección líquida, de aproximadamente 2 cm de espesor, ya presente en estudio previo y sin variación.

IMPRESIÓN:
Adenopatías mediastínicas e hiliares bilaterales y nódulos pulmonares que han permanecido estables y sugieren sarcoidosis. No observo lesiones atribuibles a diseminación neoplásica torácica. Imagen con densidad líquida a nivel del hombro derecho que se podría caracterizar con ultrasonido.